TC de tórax

Descripción de hallazgos:
Artefacto de movimiento, lo que degrada la calidad de la imagen. Vía aérea principal permeable. Tubo endotraqueal a 3 cm. de la carina. Focos de condensación de ambos lóbulos inferiores. Leve derrame pleural bilateral, mayor a derecha. Grandes vasos mediastínicos de trayecto y calibre conservados. Catéter venoso yugular derecho con extremo en vena cava superior. Corazón de tamaño normal. Leve derrame pericárdico. Linfonodos cervicales y mediastínicos bilaterales, de hasta 20 mm.

Impresión:
Focos de condensación de lóbulos inferiores. Leve derrame pleural bilateral mayor a derecha y leve derrame pericárico. Adenopatías cervicales y mediastínicas bilaterales.